TC DE TÓRAX

DESCRIPCIÓN DE HALLAZGOS:
Adecuado contraste de la arteria pulmonar y sus ramas. Leve dilatación y defectos de lleno en rama para el segmento anterior del lóbulo superior derecho con extensión subsegmentaria, compatible con trombo. Dilatación del tronco arteria pulmonar, mide 33 mm. Corazón de tamaño aumentado, por dilatación de las cámaras derechas. No se observa derrame pericárdico. Calcificaciones en arterias coronarias. Aorta torácica de calibre normal, con placas de ateroma parcialmente calcificadas parietales. Leve derrame pleural derecho. Linfonodos mediastínicos menores de 10 mm, algunos calcificados. Tráquea permeable. Abundantes secreciones en bronquios fuentes y bronquios lobares inferiores, particularmente en bronquio lobar inferior derecho está completamente ocupado por secreciones. Bronquiectasias quísticas en el lóbulo medio, língula y lóbulo inferior derecho. Engrosamiento difuso las paredes bronquiales. Atelectasia parcial de aspecto crónico del lóbulo medio y língula. Enfisema paraseptal sustancial y centroacinar confluente. Foco de condensación mal delimitado del lóbulo inferior derecho. Otros foco más pequeño de relleno alveolar en el lóbulo inferior izquierdo y peribroncovasculares en el lóbulo superior derecho. Estos focos se acompañan de densidades nodulares centrolobulillares. Hipodensidad y disminución acentuada de calibre de los vasos en el lóbulo inferior izquierdo, como signo de bronquiolitis constrictiva. No se observa lesiones óseas de carácter agresivo. Secuelas de fracturas costales posteriores izquierdas. Acuñamiento y esclerosis de cuerpos vertebrales dorsales y lumbares.

IMPRESIÓN DIAGNÓSTICA:
Tromboembolismo pulmonar de aspecto agudo segmentario anterior del lóbulo superior derecho. Focos de condensación bilaterales de predominio en lóbulo inferior derecho, compatible con neumonía multifocal, con signos de obstrucción bronquial por secreciones en el lóbulo inferior derecho. Extenso enfisema pulmonar. Signos tomográficos de hipertensión pulmonar. Bronquiectasias bilaterales. Ateromatosis aortocoronaria. Fracturas vertebrales múltiples.